HALLAZGOS: Árbol traqueobronquial principal permeable. Las opacidades lineales y en parche distribuidas principalmente en las regiones media y superior de los campos pulmonares, asociadas a opacidades reticulares, bronquiectasias y bronquiolectasias por tracción, no muestran cambios significativos. Moderado enfisema pulmonar centrolobulillar, sin cambios evidentes. No se observan focos de condensación ni nódulos sospechosos. Superficies pleurales y pericardio sin alteraciones. Dilatación de aorta ascendente hasta 40 mm. Placas ateromatosas mixtas en aorta y troncos supraaórticos. Dilatación aneurismática a nivel del nacimiento de arteria subclavia izquierda con un trombo excéntrico parcialmente calcificado. No se observan linfonodos mediastínicos aumentados de tamaño. Corazón de tamaño normal. Ateromatosis cálcica de arterias coronarias. Nódulo alargado hipodenso tiroideo izquierdo de 4 mm. No se observan lesiones óseas de aspecto agresivo. Reservorio de quimioterapia en región pectoral derecha, con extremo de catéter en vena cava superior.
IMPRESIÓN: Examen sin cambios significativos respecto a estudios previos.